TC de tórax
Descripción de hallazgos: Tráquea y bronquios principales permeables. Estructuras mediastínicas de trayecto y calibre normal. No se observa linfonodos mediastínicos aumentada tamaño. Escasas placas calcificadas las paredes aórticas. Corazón de tamaño normal. Pericardio fino. No se observan nódulos pulmonares sospechosos. Ascenso de la cifosis dorsal. Espondilosis dorsal.
Impresión: Sin hallazgos patológicos significativos.